TC de tórax
Hallazgos: Árbol traqueo-bronquial principal permeable. Marcada alteración de la arquitectura pulmonar caracterizada por panal con predominio apico-basal, subpleural, bronquiectasias cilíndricas, bronquielectasias y engrosamiento reticular sin cambios. Han aparecido algunos focos nodulares basales derechos en el interior de las imágenes quísticas. Superficies pleurales y pericardio sin alteraciones. Corazón de tamaño normal. Grandes vasos mediastínicos de trayecto y calibre normales. Ateromatosis aortica, coronaria y de vasos supraaorticos calcificada. Linfonodos mediastínicos de similar numero y cantidad que en estudio previo, ninguno de ellos de más de 10 mm en su eje menor. Ha aparecido acuñamiento vertebral del cuerpo de T11
Impresión diagnóstica: Extensa fibrosis pulmonar con patrón UIP. Acuñamiento del cuerpo vertebral de T11 Ateromatosis aortica, coronaria y de vasos supraaórticos.